Tomografía computada de tórax

Hallazgos:
Examen limitado parcialmente por artefacto de movimiento. Árbol traqueo-bronquial principal permeable. Engrosamiento bronquial y calcificación de las paredes. No se observa imágenes de condensación. Nódulos pulmonares sólidos, el de mayor tamaño de 6 mm en segmento medial del lóbulo medio. Otros nódulos más pequeños de 3 mm se ubican en los segmentos apical y posterior del lóbulo superior derecho. (Imagen 94 y 105, respectivamente) y uno subpleural en el segmento basal lateral izquierdo de 4 mm (Imagen 146). Nódulo paracisural izquierdo de 4 mm de morfología triangular, que puede corresponder a un linfonodo intrapulmonar (Imagen 110). Leve enfisema pulmonar paraseptal y centroacinar. Opacidades en vidrio esmerilado en lóbulos inferiores posiblemente por hipoinsuflación. No se observa derrame pleural. Pericardio sin alteraciones. Corazón de tamaño normal. Grandes vasos mediastínicos de calibre y trayecto conservados. Ateromatosis calcificada aórtica. No se observa linfonodos mediastínicos aumentados de tamaño. Secuelas de fracturas costales bilaterales en arcos anteriores y posteriores. Disminución de altura del cuerpo vertebral de T2 y L1, con hundimiento de su plataforma superior. No se identifican lesiones infiltrativas evidentes. Dilatación del esófago. Glándula tiroides con múltiples nódulos hipodensos bilaterales.

Impresión:
Nódulos pulmonares bilaterales, de naturaleza indeterminada. Leve enfisema pulmonar. Ateromatosis aórtica. Nódulos tiroideos bilaterales. Secuelas de fracturas costales bilaterales. Fractura con hundimiento de la plataforma superior de los cuerpos vertebrales T2 y L1.